TOMOGRAFÍA COMPUTADA DE TÓRAX

ANTECEDENTES CLÍNICOS:
Sepsis severa de persistentes. Obs foco pulmonar. Falla renal de hemodiálisis. Falla respiratoria.

HALLAZGOS:
Tubo traqueal bien situado. Ha aumentado significativamente el compromiso alveolar bilateral, con aparición de opacidades en vidrio esmerilado y de relleno alveolar que predominan en lóbulos inferiores y el lóbulo superior izquierdo. Ha aumentado el derrame pleural derecho, actualmente con contorno convexo hacía anterior que sugiere tabicación. Se ha instalado catéter de drenaje en la base del hemitórax derecho en relación con el derrame pleural. Corazón y grandes vasos sin variaciones. Leve derrame pericárdico, menor que en el estudio previo. Persisten linfonodos mediastínicos levemente aumentados de tamaño. Catéter venoso y de hemodiálisis en vena cava superior.